Tomografía computada de tórax

Hallazgos:
Cambios postquirúrgicos de mastectomía izquierda. Atelectasias segmentarias del LM y LID. Cambios actínicos en el lóbulo superior izquierdo. Ascenso del hemidiafragma derecho. Árbol traqueo-bronquial principal permeable. Enfisema centrolobulillar leve. Patrón de atenuación en mosaico con predominio en língula. Múltiples imágenes nodulares pleurales derechas que han aumentado en número y tamaño, la de mayor tamaño en la cisura mayor mide 7 mm (antes 5 mm). Nódulos pleurales en el segmento posterior del lóbulo inferior izquierdo hasta 5 mm. Corazón de tamaño normal. Leve cantidad de líquido pericárdico. Conglomerado adenopático hiliar mediastínico superior derecho de 53 mm en su eje mayor (previo 40 mm), que comprime la vena braquiocefálica derecha, parte de la vena cava superior y del cayado vena ácigos , con paso filiforme del contraste a través de la vena braquiocefálica y numerosas colaterales venosas mediastínicas y en la pared torácica. Adenopatías paratraqueales superiores e inferiores derechas, paratraqueal inferior izquierda e hiliares izquierdas de hasta 22 mm a nivel paratraqueal inferior derecho (previo 20 mm). Adenopatía mamaria interna derecha de 9 mm No se observa lesiones óseas traumáticas ni destructivas.

Impresión:
Aumento de tamaño de las adenopatías mediastínicas, hiliares y de la cadena mamaria interna derecha, con conglomerado mediastínico e hiliar derecho que determina un síndrome de vena cava superior. Mayor compromiso nodular pleural derecho y aparición de pequeños nódulos pleurales basales izquierdos. Enfisema pulmonar.